Tomografía computada de tórax
Hallazgos: Derrame pleural derecho de moderada cuantía y leve a izquierda. Condensación de ambos lóbulos inferiores. Cámaras cardíacas discretamente aumentadas de tamaño. No se observa derrame pericárdico. Catéter de Swan Ganz con su extremo distal en rama interlobar derecha. Se observa neumotórax. Línea venosa en vena cava superior.